INFORME DE TC DE TÓRAX

DESCRIPCIÓN DE HALLAZGOS:
Árbol traqueo bronquial principal permeable. Escasas secreciones traqueales que se movilizan con la tos. Enfisema paraseptal leve. Atelectasia redonda del lóbulo inferior izquierdo estable, además pequeñas bandas atelectásicas en la base izquierda. No se observan focos de condensación. Nódulos peribroncovasculares en el lóbulo inferior izquierdo de 8 mm cada uno (imagen 207, 208), han aumentado de tamaño. Nódulo sólido del lóbulo inferior derecho de 4 mm (imagen 187) sin cambios con respecto a estudio previo. No se observa derrame pleural ni derrame pericárdico. Corazón de tamaño normal. Cambios postquirúrgicos de reemplazo valvular aórtico y aorta ascendente. Disección residual del arco y aorta descendente toracoabdominal, con extensión a tronco braquiocefálico (con falso lumen trombosado), y subclavia izquierda, estable en diametro. Diámetro máximo de la aorta descendente 48 mm. Colaterales venosas en el mediastino. No se observan linfonodos mediastínicos aumentados de tamaño. No han aparecido lesiones del esqueleto torácico. Reservorio de quimioterapia en región pectoral derecha con extremo distal en la vena cava superior Alambres de esternotomía continuos. Pequeña hernia hiatal por deslizamiento.

IMPRESIÓN DIAGNÓSTICA:
Aumento de tamaño de nódulos pulmonares del lóbulo inferior izquierdo. Resto del estudio sin variaciones significativas.